Descripción de hallazgos: Examen técnicamente adecuado, con opacificación apropiada de la arteria pulmonar y sus ramas. No se observa defectos de llene sugerentes de trombo. Examen no diagnóstico en las bases pulmonares por artefactos de movimiento.. Tronco de la arteria pulmonar mide 29 mm de diámetro. Aorta de calibre normal con ateromatosis. Cámaras cardiacas de tamaño conservado, con relación VD/VI < 1. . Ateromatosis cálcica en el territorio de la arteria coronaria izquierda. Árbol traqueo-bronquial principal permeable. Progresión del compromiso pulmonar, agregándose nuevas areas de condensación y vidrio esmerilado. Los focos preexistentes se han retraido y aumentado su densidad, haciéndose evidente en algunas zonas un patrón perilobulillar que puediera corresponder a signo de organización. No se observa derrame pleural ni pericárdico. Adenopatías paratraqueales anteriores de similar tamaño. Esqueleto torácico sin lesiones de aspecto agresivo. Se mantienen sin cambios los hallazgos descritos previamente en el abdomen.
Impresión diagnóstica: Sin evidencia de tromboembolia pulmonar. Control de neumonía por COVID-19 con progresión del compromiso pulmonar, caracterizado por aparición de focos de condensación multifocales y nuevas áreas de vidrio esmerilado. Ateromatosis aortocoronaria y supraórtica. Resto del estudio sin cambios.